Hallazgos:
Cambios postquirúrgicos en pared del tórax y mediastino por cirugía cardiaca reciente. Se logra adecuado contraste a nivel de la aorta, la que es permeable, de calibre conservado, sin evidencia de disección, trombo intramural ni úlcera penetrante. Las medidas de la aorta son: Raíz Anillo: 21 mm, Porción sinusal: 31 mm, Unión sinotubular: 29 mm Aorta ascendente: 31 mm, Arco: 27 mm Istomo: 30 mm Aorta descendente proximal: 24 mm Aorta descendente media: 24 mm. Aorta descendente supradiafragmática: 21 mm Placas de ateroma en arterias coronarias. Arteria pulmonar a nivel de la bifurcación de calibre normal, sin evidencia de trombos en sus ramas principales. Cámaras cardiacas de tamaño normal, sin desviación de septo y con relación VD/VI menor a 1. No se observa derrame pericárdico. Árbol tráqueo-bronquial principal permeable. Atelectasias pasivas de los segmentos basales posteriores, basales laterales y superiores de ambos lóbulos inferiores. Derrame pleural de leve cuantía y baja densidad, algo mayor a derecha. No se observa linfonodos mediastínicos aumentados de tamaño. Esternotomía con alambres metálicos de cerclaje, sin evidencia de consolidación. Electrodos de estimulación cardiaca.

Impresión:
Examen sin evidencia de disección de la aorta torácica. Cambios postquirúrgicos en pared del tórax y mediastino. Derrame pleural bilateral y atelectasias pasivas en ambos lóbulos inferiores. Ateromatosis cálcica coronaria.